Descripción de hallazgos: Árbol tráqueo-bronquial principal permeable. Material de sutura en relación a cambios postquirúrgicos del lóbulo superior derecho y segmento superior del lóbulo inferior derecho. Opacidades reticulares periféricas en las zonas de declive que en las adquisiciones de prono remiten. Nódulo de 6 mm en el segmento apical del lóbulo superior derecho de contornos bien delimitados (imagen 90). No se observan focos de condensación. Superficies pleurales sin alteraciones. No se observa derrame pleural. Corazón de tamaño normal. Pericardio fino. Grandes vasos mediastínicos de trayecto y calibre conservados. No se observa linfonodos aumentados de tamaño. No se observa lesiones óseas traumáticas ni infiltrativas.
Impresión: Cambios postquirúrgicos derechos. Pequeño nódulo pulmonar apical derecho inespecífico.